HALLAZGOS: Examen con artefacto de movimiento, en estas condiciones: Tráquea y bronquios principales permeables. Foco de condensación que compromete el lóbulo inferior derecho. No se identifica nódulos sospechosos. Leve derrame pleural bilateral mayor derecha. Corazón de tamaño normal. Pericardio sin alteraciones. Grandes vasos mediastínicos de trayecto y calibre normales. No se observan linfonodos mediastínicos aumentados de tamaño. Espondilosis dorsal multisegmentaria. Hígado de tamaño normal, con contornos nodulares y leves aumento del lóbulo caudado. Vesícula normalmente distendida con dos cálculos calcificados en su interior.
IMPRESIÓN: Foco de condensación en el lóbulo inferior derecho de aspecto inflamatorio-infeccioso. Leve derrame pleural bilateral mayor a derecha. Algunos signos de daño hepático crónico. Colecistolitiasis.